Hallazgos:
Árbol traqueo-bronquial principal permeable. Pulmones sin imágenes de condensación ni nódulos. Banda parenquimatosa densa en el segmento antero-medial del LII, sin cambios. Superficies pleurales y pericardio sin alteraciones. Corazón de tamaño normal. Grandes vasos mediastínicos de trayecto y calibre normales. No se observa linfonodos mediastínicos aumentados de tamaño. Nódulo tiroideo en el lóbulo izquierdo parcialmente calcificado, sin cambios. Esqueleto torácico sin lesiones traumáticas ni infiltrativas evidentes.

Impresión:
Examen sin evidencias de diseminación torácica de primario conocido. Nódulo tiroideo izquierdo.